TC DE TÓRAX
HALLAZGOS: Árbol traqueo bronquial principal permeable. Pulmones adecuadamente insuflados. En el segmento superior del lóbulo inferior izquierdo se identifica un nódulo pulmonar sólido, de borde levemente lobulado, que mide 11 mm. y presenta pequeña cavitación exéntrica. No se identifican otros nódulos ni imágenes de condensación. Superficies pleurales sin alteraciones. Corazón de tamaño normal. Pericardio sin alteraciones. Grandes vasos mediastínicos de trayecto y calibre conservado. No se identifican linfonodos mediastínicos aumentados de tamaño. Esqueleto torácico sin alteraciones.
IMPRESIÓN: Nódulo pulmonar sólido cavitado, sospechoso de malignidad.